Informe de TC de tórax
Hallazgos: Árbol traqueo-bronquial principal permeable. Parénquima pulmonar sin imágenes de condensación ni nódulos mayores de 3 mm. Finas bandas atelectasicas subsegmetarias bibasales. Corazón de tamaño normal. Válvula mitral protésica. No se observa derrame pericárdico. Grandes vasos mediastínicos de trayecto y calibre normales No se observan linfonodos mediastínicos aumentados de tamaño. No se observa derrame pleural. Lesión de aspecto secuelar en la 3a costilla derecha.
Impresión diagnóstica: Examen sin evidencias de lesión traumática actual.